TC de tórax

Hallazgos:
Árbol tráqueo-bronquial principal permeable. Grandes vasos mediastínicos de trayecto y calibre normal. Escasas placas calcificadas en las paredes aorticas. Pequeño nodulo de 4 mm en el segmento basal posterior del lobulo inferior derecho, sin variaciones. Escasas imágenes de enfisema paraseptal en el lóbulo inferior lóbulo superior derecho. No se observa derrame pleural. No se observa linfonodos mediastínicos aumentados de tamaño. Corazón de tamaño normal.

Impresión diagnóstica:
Enfisema paraseptal en lobulo superior derecho. Pequeño nódulo de naturaleza indeterminada en el lobulo inferior derecho, estable en tamaño